Informe de TC de tórax
Descripción de hallazgos: El árbol traqueo bronquial principal se observa permeable. No se observan focos de condensación pulmonar. En mediastino se observan linfonodos prevasculares, pretraqueales superiores , paratraqueales derechos superiores e inferiores, paratraqueales inferiores izquierdos y subcarinales discretamente aumentados de tamaño, con enriquecimiento periférico y centro hipodenso. La zona más comprometida es el sector subcarinal. También se observa pequeños linfonodos hiliares de similares características. Cámaras cardíacas de tamaño normal. Cuerpo extraño metálico en el disco intervertebral L1-L2.
Impresión: Las imágenes descritas son compatibles con una tuberculosis mediastínica.